Informe de TC de tórax
Hallazgos: Árbol traqueo-bronquial principal permeable. Pulmones adecuadamente insuflados, sin imágenes de condensación ni nódulos sospechosos. Densidades irregulares de aspecto cicatricial en ambos vértices pulmonares. Superficies pleurales y pericardio sin alteraciones. Corazón de tamaño normal. Grandes vasos mediastínicos de trayecto y calibre normales. Ttronco de la arteria pulmonar de calibre normal, mide 23 mm. Calcificación de la válvula aórtica. Placas calcificadas en las aorta. No se observan linfonodos mediastínicos aumentados de tamaño. No se observan lesiones óseas agresivas. Espondilosis dorsal. Lesiones hepáticas focales de aspecto quístico.
Impresión diagnóstica: Ateromatosis aórtica. Esclerosis calcificada de la válvula aórtica